Informe de TC de tórax
Descripción de hallazgos: No se observan defectos de llene en el árbol arterial pulmonar compatibles con trombos. Tronco de la arteria pulmonar de 27 mm de diámetro., de calibre normal. Cámaras cardiacas de tamaño conservado, con relación VD/VI < 1. Grandes vasos mediastínicos sin alteraciones significativas. Adenopatía cervical inferior derecha de 11 mm sin cambios. Han disminuido de tamaño de las adenopatías axilares bilaterales siendo actualmente menores de 10 mm a excepción de una a derecha de 17 mm de eje menor. Superficies pleurales y pericardio sin alteraciones. Árbol traqueo-bronquial principal permeable. Pulmones sin imágenes de condensación, vidrio esmerilado ni nódulos sospechosos. Algunas bandas y opacidades en el aspecto posterior de ambos campos pulmonares, de aspecto atelectásico. Esqueleto torácico sin lesiones traumáticas ni infiltrativas evidentes.
Impresión diagnóstica: Examen sin evidencias de tromboembolismo pulmonar. Disminución de tamaño y número de las adenopatías axilares bilaterales, con persistencia de una derecha de 17 mm.